ANTECEDENTES CLÍNICOS: Cirrosis hepática. Hepatocarcinoma.
HALLAZGOS: Vía aérea permeable y de calibre normal. Parénquima sin focos de condensación. Bandas atelectásicas basales bilaterales. Ascenso del hemidiafragma derecho. No se observan nódulos sospechosos. Pleura normal. Aorta de trayecto y calibre conservado. Arteria pulmonar de calibre normal. Linfonodos mediastínicos e hiliares sin alteraciones. Circulación colateral periesofágica. Osteopenia y cambios degenerativos leves de columna. Calcificaciones gruesas en la región mamaria izquierda.
IMPRESIÓN: Examen sin evidencia de diseminación torácica. Atelectasias basales bilaterales.